INFORME DE TC DE TÓRAX
HALLAZGOS: Disección de aorta abdominal y torácica de curso ascendente, desde el sitio de inserción de la endoprótesis aórtica abdominal, actualmente hasta el arco aórtico. En este examen se observa un hematoma en la pared de la aorta ascendente y arco aórtico, que ha regresado parcialmente, pasando de un espesor máximo de 18 mm a 5 mm. La disección de la aorta descendente sigue un curso similar al examen previo. Persiste disección del tronco arterial braquiocefálico, arterias subclavia derecha y carótidas comunes. La arteria subclavia izquierda ya no se observa disecada. Arterias coronarias derecha e izquierda permeables, emergen del lumen verdadero. No se observan extravasaciones del contraste ni colecciones en el tórax. Tronco de la arteria pulmonar de calibre normal, sin trombos en sus ramas principales. Cámaras cardiacas de tamaño conservado. Ha aparecido moderado hemopericardio, de aproximadamente 17 mm de espesor. Derrame pleural laminar a izquierda, asociado a atelectasias bibasales. Árbol tráqueo bronquial principal permeable. Bronquiectasias aisladas en el lóbulo superior derecho. No se identifican focos de condensación ni nódulos de aspecto sospechoso. No se observa linfonodos mediastínicos aumentados de tamaño. Catéter venoso central izquierdo con su extremo distal contactando la pared del tronco braquiocefálico venoso ipsilateral. Pequeña hernia hiatal por deslizamiento. Secuelas de fracturas costales izquierdas.
IMPRESIÓN: Control de disección aórtica tipo A de Stanford, con extensión a troncos supraaórticos y regresión parcial del hematoma intramural de la aorta ascendente, sin evidencia de signos de progresión de la disección. Moderado hemopericardio.